Informe de TC de tórax

Hallazgos:
Tráquea y bronquios principales permeables. En el parénquima pulmonar no se observan nódulos ni signos de enfermedad intersticial. Superficies pleurales normales. Corazón y grandes vasos de configuración y calibre conservado. No se observan linfonodos mediastínicos aumentados de tamaño.

Impresión diagnóstica:
Examen sin evidencias de diseminación secundaria intra torácica.